Informe de TC de tórax

Descripción de hallazgos:
Traquea y bronquios principales permeables. Opacidades reticulares bilaterales, de predominio basal y periférico, asociado a áreas en vidrio esmerilado y bronquiectasias por tracción. Nódulos centrolobulillares en vidrio esmerilado, bilaterales y difusos, principalmente en lóbulos superiores y segmento apicales de ambos lóbulos inferiores. Quiste pulmonar de 15 mm en el lóbulo inferior izquierdo. Nódulos de aspecto solidó, ubicados en ambos lóbulos inferiores y lóbulo superior izquierdo, que miden hasta 8 mm. Grandes vasos mediastínicos de trayecto conservado. Severa dilatación del tronco de la arteria pulmonar que mide 49 mm y de la arteria interlobar derecha que mide 35 mm. Aorta torácica de calibre conservado. Corazón aumentado de tamaño a expensas de las cavidades derechas. Pericardio sin alteraciones. Placas de ateroma calcificadas en aorta ascendente y arco aórtico. Aumento de volumen e hipodensidad tiroidea derecha con leve desplazamiento de la traquea a izquierda.

Impresión:
Enfermedad pulmonar intersticial fibrosa. Nódulos pulmonares bilaterales de naturaleza indeterminada. Severa dilatación del tronco de la arteria pulmonar y dilatación de cavidades derechas, compatible con hipertensión pulmonar.